Informe de TC de tórax

Hallazgos:
Prótesis valvular aórtica bien posicionada. Ostium de arterias coronarias permeables. Arco aórtico con algunas calcificaciones parietales, sin cambios. Endoprótesis ubicada en aorta torácica descendente presente estructura continua e indemne, sin variación de posición respecto a estudio previo. El segmento aneurismático excluído por la prótesis presenta un diámetro máximo de 53 mm. sin identificarse flujo residual ni evidencias de filtración. Tronco supraaórticos permeables. Resto de grandes vasos mediastínicos de calibre y trayecto normales. No se observa derrame pleural. Pericardio sin alteraciones. Corazón de tamaño normal. Arbol tráqueo bronquial principal permeable. No se observan focos de condensación. Discreto enfisema centro lobulillar predominantemente en lóbulos superiores. Atelectasias subsegmentarias en ambas bases pulmonares. Dos nódulos pulmonares sólidos en el segmento medial del lóbulo medio de 5 y 4 mm., este último adosado a la cisura, probablemente un linfonodo, sin cambios respecto a estudio previo.

Impresión diagnóstica:
Control de aneurisma aórtico torácico roto operado, sin cambios significativos respecto a estudio previo. Nódulos pulmones de naturaleza indeterminada. Ateromatosis aórtica y de troncos supraaórticos.